TC de tórax
Hallazgos: Árbol traqueo bronquial principal permeable. Pulmones sin focos de condensación. No se observan nódulos pulmonares de aspecto sospechoso. No se observa derrame pleural. Superficies pleurales y pericardio sin alteraciones. Corazón de tamaño normal. Grandes vasos mediastínicos de trayecto y calibre conservado. Linfonodos mediastínicos de tamaño normal. No se observan lesiones traumáticas ni infiltrativas en esqueleto torácico.
Impresión diagnóstica: Examen sin hallazgos sugerentes de diseminación en el tórax